Informe de TC de tórax
Hallazgos: Árbol traqueo-bronquial principal permeable. Pulmones adecuadamente insuflados, sin imágenes de condensación. Nódulos calcificados de 7 mm en el segmento superior del lóbulo inferior izquierdo y lingular de 5 mm, benignos. Persiste pequeño nódulo en la língula de 4 mm, descrito previamente, sin cambios. Superficies pleurales y pericardio sin alteraciones. Corazón de tamaño normal. Grandes vasos mediastínicos de trayecto y calibre normales. No se observan linfonodos mediastínicos aumentados de tamaño. Espondilosis multisegmentaria, no se observan lesiones óseas agresivas.
Impresión diagnóstica: Sin hallazgos de significado patológico.